Tomografía computada de tórax
Hallazgos: Se obtiene contraste adecuado de la arteria pulmonar y sus ramas. El tronco de la arteria pulmonar se observa de calibre normal. No se identifica defectos de llene sugerente de trombos en arterias pulmonares. Discreto aumento de tamaño de las cámaras cardíacas. La relación ventrículo derecho ventrículo izquierdo es menor a 1. Derrame pleural bilateral de moderada cuantía. Algunos septos engrosados en ambos campos pulmonares asociado a aumento de grosor del intersticio axial posiblemente por algún grado de congestión pulmonar.
Impresión: Examen negativo para tromboembolismo pulmonar. Signos sugerentes de congestión pulmonar.